TC DE TÓRAX

ANTECEDENTES:
Cáncer de vejiga operado. No se cuenta con tomografías previas.

HALLAZGOS:
Vía aérea principal permeable. No se observa focos de condensación ni nódulos pulmonares mayores de 5 mm. Mínimo enfisema pulmonar paraseptal. Superficie pleural lisa, sin derrame. Grandes vasos mediastínicos permeables y de calibre normal. Corazón de tamaño normal, no se observa derrame pericárdico. Linfonodos mediastínicos de tamaño normal. Esqueleto torácico sin lesiones infiltrativas.

IMPRESIÓN:
Sin evidencia de diseminación secundaria.